Informe de TC de tórax

Hallazgos:
Examen técnicamente adecuado, con buena opacificación de la arteria pulmonar y sus ramas. No se observan defectos de llene en el árbol arterial pulmonar compatibles con trombos. Tronco de la arteria pulmonar de 28mm de diámetro. Cámaras cardiacas de tamaño conservado, con relación VD/VI < 1. Grandes vasos mediastínicos sin alteraciones. No se observan linfonodos mediastínicos aumentados de tamaño. Superficies pleurales y pericardio sin alteraciones. Árbol traqueo-bronquial principal permeable. Pulmones adecuadamente insuflados, sin imágenes de condensación. Pequeños nódulos basales bilaterales de 4 y 5mm, se aspecto indeterminado. Incidentalmente se observa un hemangioma en el cuerpo vertebral T5 y aparente engrosamiento parietal del fondo de la vesicula.

Impresión:
Examen sin evidencias de tromboembolismo pulmonar. Aparente engrosamiento de pared vesicular, se sugiere su estudio dirigido.